TOMOGRAFÍA COMPUTADA DE TÓRAX

DESCRIPCIÓN DE HALLAZGOS:
Vía aérea principal permeable. No se observa focos de condensación ni nódulos pulmonares mayores de 4 mm. Fenómenos atelectásicos en los segmentos anterior del lóbulo superior izquierdo y basal posterior del lóbulo inferior derecho. No se observa derrame pleural. Grandes vasos mediastínicos permeables y de calibre conservado. Origen común de tronco arterial braquiocefálico y arteria carótida común izquierda, como variante anatómica. Corazón de tamaño normal, con aumento de grosor de las paredes del ventrículo izquierdo. Calcificaciones en arterias coronarias y signos de cirugía de revascularización miocárdica. Linfonodos mediastínicos normales. Esqueleto torácico sin lesiones destructivas. Alambres de esternotomía continuos y electrodos epicárdicos.

IMPRESIÓN:
Ateromatosis coronaria. Hipertrofia ventricular izquierda.